Hallazgos:
Aorta torácica de calibre y trayecto conservados en todos sus segmentos. No se observa engrosamientos parietales, flap de disección, hematoma intramural ni úlceras penetrantes. Tampoco se observa cambios inflamatorios del tejido adiposo perivascular. Medidas de la aorta: Segmento Medida (mm) Anillo valvular aórtico 22 Porción sinusal 33 Unión sino-tubular 26 Aorta ascendente proximal 32 Aorta ascendente distal 32 Arco aórtico transverso 31 Arco aórtico distal 27 Istmo 25 Aorta descendente 23 Los troncos supraaórticos se encuentran permeables, de calibre y configuración habitual. Como variante anatómica, la arteria vertebral izquierda nace directamente del arco aórtico. Tronco de la arteria pulmonar de calibre normal, mide 25 mm de diámetro. Corazón aumentado de tamaño a expensas de los ventrículos. Cicatriz de infarto en pared inferior basal y pared anterior del tercio apical del VI, conocidas. Aparente defecto del tabique interventricular en la región basal de 9 mm. Análisis de arterias coronarias: El nacimiento de las arterias coronarias es normal. - Coronaria derecha: es evaluable en su trayecto proximal y medio, en su origen alcanza hasta 5 mm de diámetro, luego presenta una oclusión completa a 7 mm del ostium, con flujo filiforme en el tercio distal. Arteria descendente posterior filiforme. - Tronco izquierdo: vaso largo de 15 mm de longitud, evaluable en todo su trayecto, sin artefactos, sin placas de ateroma ni zonas de estenosis. - Descendente anterior: Evaluable en todo su trayecto, sin artefactos. Presenta un aneurisma fusiforme de aproximadamenre 25 mm de longitud y 12 mm de diámetro mayor, con placas hipodensas en su porción proximal y distal, sin estenosis significativa. Arterias diagonales permeables. - Circunfleja: Evaluable en todo su trayecto, sin artefactos. Presenta desde su origen un aneurisma sacular de 18 mm de longitud y 10 mm de diámetro mayor. Presenta irregularidades parietales sin estenosis significativa. Primera arteria obtusa marginal permeable. Linfonodos mediastínicos de tamaño normal. Superficies pleurales y pericardio sin alteraciones. No se observa derrame. Árbol traqueo-bronquial principal permeable. Pulmones sin imágenes de condensación ni nódulos sospechosos. Atelectasias subsegmentarias en segmento lingular y ambas bases. Esqueleto torácico sin lesiones.

Impresión diagnóstica:
Estudio de aorta torácica, sin hallazgos patológicos. Aneurismas de arterias coronarias descendente anterior y circunfleja, con las características descritas, sin cambios significativos respecto a examen previo. Considerar secuelas de enfermedad de Kawasaki. Oclusión proximal de la arteria coronaria derecha. Secuelas isquémicas en VI, conocidas. Posible CIV.